TC de tórax
Descripción de hallazgos: Examen técnicamente limitado por artefacto de movimiento, pero con buena opacificación de la arteria pulmonar y sus ramas. En estas condiciones no se observan defectos de llene en el árbol arterial pulmonar compatibles con trombos. Tronco de la arteria pulmonar de 27 mm de diámetro. La aorta ascendente mide 28 mm. Placas de ateroma calcificadas a nivel del arco aórtico , origen de los troncos supraaórticos y de arterias coronarias. Cámaras cardiacas aumentadas de tamaño con mayor compromiso del ventrículo izquierdo. Calcificación del anillo valvular mitral. No se observan linfonodos mediastínicos aumentados de tamaño. Superficies pleurales y pericardio sin alteraciones. Escaso derrame pleural izquierdo Árbol traqueo-bronquial principal permeable. Pulmones hipoinsuflados, con algunas áreas parcheadas en vidrio esmerilado de predominio en lóbulos superiores y en el lóbulo medio, principalmente a nivel peribronquial. Engrosamiento de las paredes bronquiales, asociado a prominencia de los septos interlobulillares y de la cisura mayor derecha. No se observan nódulos de aspecto sospechoso. Esqueleto torácico sin lesiones traumáticas ni infiltrativas evidentes.
Impresión: Examen sin evidencias de tromboembolismo pulmonar. Los hallazgos descritos a nivel del parénquima pulmonar impresionan estar en contexto congestivo. Cardiomegalia, de predominio izquierda. Calcificación del anillo valvular mitral. Escaso derrame pleural izquierdo. Ateromatosis cálcica aórtica, de troncos supraaórticos y de coronarias.